TC de tórax
Hallazgos: Árbol tráqueo-bronquial principal permeable, con tráquea con deformidad en sable. Campos pulmonares adecuadamente expandidos. Enfisema paraseptal y centrolobulillar bilateral, de predominio en lóbulos superiores de leve mayor cuantía que en examen previo. Opacidades periféricas en vidrio esmerilado en los lóbulos inferiores Grandes vasos de calibre conservado, con calcificaciones en el plano de la válvula aórtica y en el anillo de la válvula mitral, arterias coronarias y arco aórtico. Corazón de tamaño normal. No se observa derrame pericárdico. Bandas densas de aspecto cicatricial en el segmento lingular inferior y segmento ápico-posterior del lóbulo superior izquierdo sin variaciones. Linfonodos paratraqueales y subcarinales de hasta 8 mm de diámetro menor.
Impresión diagnóstica: Leve aumento del enfisema pulmonar paraseptal y centroacinar. Lesiones de aspecto cicatricial de segmentos lingular inferior y apicoposterior sin variaciones. Opacidades perifericas en vidrio esmerilado que pueden corresponder a focos de neumonia descamativa en paciente fumador.